TC de tórax

Descripción de hallazgos:
Árbol traqueo-bronquial principal permeable. No se observa focos de condensación. Persisten los nódulos pequeños del segmento anterior del LSD y segmento lateral del LM, sin cambios. No han aparecido otros nódulos. Cambios fibróticos focales en relación osteofitos en la región medial del lóbulo inferior derecho. Superficies pleurales y pericardio sin alteraciones. Corazón de tamaño normal. Calcificaciones en arterias coronarias. Grandes vasos mediastínicos de trayecto y calibre normales. Placas calcificadas en aorta y origen de vasos supra-aórticos. No se observan linfonodos mediastínicos aumentados de tamaño. Esqueleto torácico sin lesiones traumáticas ni infiltrativas evidentes. Nódulo tiroideo hipodenso en el istmo sin cambios.

Impresión diagnóstica:
Pequeños nódulos pulmonares derechos de naturaleza indeterminada, sin cambios. Ateromatosis aortocoronaria.